Informe de TC de tórax

Hallazgos:
Tráquea y bronquios principales permeables. No se observan imágenes de condensación. Nódulos pulmonares sólidos, uno de 3 mm y dos de 4 mm en el lóbulo superior izquierdo (imágenes 95 y 118 respectivamente). Leve enfisema paraseptal y centroacinar de predominio en lóbulos superiores. Pericardio sin alteraciones. No se observa derrame pleural. Grandes vasos mediastínicos de calibre y trayecto conservados. Corazón de tamaño normal. No se observan adenopatías mediastínicas. Esqueleto torácico sin lesiones de aspecto infiltrativo ni destructiva evidentes.

Impresión:
Pequeños nódulos pulmonares izquierdos de naturaleza indeterminada. Enfisema pulmonar leve.